Informe de TC de tórax

Hallazgos:
Artefacto por movimiento respiratorio. Tráquea y bronquios principales permeables. Leve engrosamiento bronquial difuso. No se observa focos de condensación. Pequeños nodulillos periféricos en lóbulos superiores, posiblemente en relación con hábito tabáquico. No se observa nódulos sospechosos. Nódulo poligonal de 6 mm en relación a la cisura mayor, con aspecto de linfonodo intrapulmonar. Pleura y pericardio sin alteraciones. Corazón de tamaño normal. Grandes vasos mediastínicos de calibre y trayecto normales. Escasas calcificaciones en la aorta ascendente. Linfonodos mediastínicos e hiliares menores a 10 mm. Linfonodo axilar derecho de 16 mm. No se observa lesiones óseas destructivas. Nódulos mamarios derechos calcificados.

Impresión:
Ateromatosis aórtica leve. Pequeña adenopatía axilar derecha, inespecífica.